TC de tórax
Hallazgos: Árbol traqueo bronquial principal permeable. Leve dilatación bronquial cilíndrica en lóbulo medio, língula y lóbulos inferiores. Leve enfisema paraseptal y trazas de enfisema centrolobulillar. No se observan focos de condensación ni nódulos pulmonares. Escasas densidades lineales periféricas bibasales, inespecíficas. Superficies pleurales y pericardio sin alteraciones Corazón de tamaño normal. Calcificaciones en arterias coronarias. Grandes vasos mediastínicos permeables, de trayecto y calibre conservados. Placas de ateroma parietales aórticas calcificadas y no calcificadas. No se observan linfonodos hiliares ni mediastínicos aumentados de tamaño. Espondilosis dorsal, no se observan lesiones óseas destructivas. Pequeñas hernias diafragmáticas posteriores bilaterales, con contenido adiposo. Calcificación pequeña en el istmo tiroideo.
Impresión: Estudio sin evidencia de diseminación torácica. Enfisema pulmonar. Algunas bronquiectasias bilaterales. Ateromatosis aortocoronaria.